TC de tórax
Hallazgos: Vía aérea principal permeable. Engrosamiento difuso de las paredes bronquiales. Secreciones en el lumen de la tráquea y bronquios principales. No se observa focos de condensación. Múltiples nódulos pulmonares bilaterales de distinto tamaño, de distribución aleatoria, los de mayor tamaño peribroncovasculares en el lóbulo inferior derecho de hasta 12 mm. Leve engrosamiento septal en los lóbulos superiores. Derrame pleural bilateral leve. Neumotórax laminar derecho. Tiroides aumentada de tamaño, con nódulos bilaterales. Grandes vasos mediastínicos permeables y de calibre conservado. Placas de ateroma parietales aórticas. Corazón de tamaño normal. Extensas calcificaciones en arterias coronarias. No se observa derrame pericárdico. Calcificaciones en los velos de la válvula aórtica. Linfonodos cervicales inferiores izquierdos, mediastínicos paratraqueales superiores derechos e inferiores bilaterales, hiliares bilaterales, y paracardíacos de hasta 21 mm de la región cervical izquierda. Sin lesiones óseas de carácter destructivo. Acentuados cambios degenerativos glenohumerales. Catéter central derecho con extremo distal en vena cava superior. Signos de daño hepático crónico asociado a moderada ascitis, descritos en examen reciente.
Impresión: Nódulos pulmonares bilaterales y adenopatías cervicales inferiores izquierdas, hiliares y mediastínicas, sugerentes de implantes secundarios. Derrame pleural bilateral. Neumotórax laminar derecho. Ateromatosis aortocoronaria. Bocio nodular.